Tomografía computada de tórax
Antecedentes clínicos: Sepsis, falla renal aguda.
Hallazgos: Vía aérea principal permeable. Opacidades de relleno alveolar de distribución parcheada en los segmentos apical y posterior de lóbulo superior derecho, basal anterior del lóbulo inferior derecho y segmento superiores de los lóbulos inferiores. Condensación y atelectasia bibasales . Derrame pleural bilateral leve. Grandes vasos mediastínicos de calibre conservado. Corazón de tamaño normal. Moderado derrame pericárdico. No se observa linfonodos mediastínicos aumentados de tamaño. Tiroides heterogénea, con pequeños nódulos bilaterales hipodensos. Esqueleto torácico sin lesiones destructivas.
Impresión: Opacidades de relleno alveolar bilaterales de aspecto inflamatorio - infeccioso. Derrame pleural bilateral. Moderado derrame pericárdico.